TC de tórax
Hallazgos: Árbol tráqueo-bronquial principal permeable. Grandes vasos mediastínicos de trayecto y calibre normal. Ateromatosis cálcica del arco aórtico y de la aorta descendente. Leve enfisema centrolobulillar bilateral difuso. Opacidad en vidrio esmerilado nodular de 9mm en segmento posterior de lóbulo superior derecho. Condensación de los segmentos basales del lóbulo inferior derecho y del segmento lingular inferior. Nódulo calcificado de 5mm en el segmento posterior del lóbulo superior derecho. Leve derrame pleural a derecha y laminar a izquierda. Linfonodos calcificados paratraqueales derechos. Corazón de tamaño normal.
Impresión: Condensación de los segmentos basales del lóbulo inferior derecho y del segmento lingular inferior. Opacidad nodular en vidrio esmerilado en el lóbulo superior derecho que se sugiere controlar Leve derrame pleural bilateral, mayor a izquierda. Leva enfisema pulmonar bilateral